Informe de TC de tórax
Hallazgos: Tráquea y bronquios principales permeables y de calibre normal. El extremo distal del tubo traqueal se encuentra a 1.6 cm. de la carina. En el parénquima se observa condensación en ambos lóbulos inferiores, mayor a izquierda asociado a leve derrame pleural. En el lado izquierdo hay un pequeño lóculo de este derrame en la región superior. En el resto del parénquima no se observan nódulos ni opacidades de relleno alveolar. En el mediastino los grandes vasos presentan calibre y configuración normal. Catéter de Swan Ganz con extremo en arteria pulmonar derecha. Corazón de tamaño conservado. Linfonodos mediastínicos aumentados de tamaño, no mayores de 10 mm.
Impresión: Condensación pulmonar basal bilateral mayor a izquierda asociado a derrame pleural. El derrame izquierdo está loculado en la región superior. Tubo traqueal cercano a la carina.